Informe de TC de tórax
Hallazgos: Persisten las extensa opacidades en vidrio esmerilado en el lóbulo superior derecho. El foco de condensación ha aumentado discretamente, desapareciendo la imagen de excavación, posiblemente inundada por secreciones o sangre. Han aparecido densidades centro lobulillares en el segmento superior del lóbulo inferior derecho. Persiste el foco de condensación en el segmento basal del lóbulo inferior derecho. En el lado izquierdo ha aparecido un extenso derrame con atelectasia pasiva de segmentos basales del lóbulo inferior. En la zona mamaria interna izquierda a la altura de la arteria pulmonar, se observa aumento de volumen de partes blandas de 2,4 cm en el eje transverso. Tubo endotraqueal en posición adecuada. Sonda transesofágica avanzada hasta estómago.
Impresión: Enfermedad pulmonar multifocal cuya naturaleza no es posible precisar con este metodo. Derrame pleural izquierdo.